TC DE TÓRAX

DESCRIPCIÓN DE HALLAZGOS:
Se observa acentuados engrosamientos pleurales nodulares a izquierda, que predominan hacia la base, de hasta 20 mm de grosor, y compromete pleura mediastínica, asociado a engrosamiento septal del intersticio axial ipsilateral, de aspecto neoplásico, además se observa múltiples nódulos pleurales a derecha de hasta 8.5 mm en LID, probablemente en el mismo contexto. Líneas densas en el espesor del espacio pleural izquierdo, pueden ser por pleurodesis. Árbol tráqueo-bronquial principal permeable. Sonda enteral en esófago. Grandes vasos mediastínicos de trayecto y calibre normal. En el segmento lateral del LM se observa opacidad pulmonar de 6.5 mm que presenta componentes lineales que sugieren impactación mucosa. Adenopatías en ventana aorto pulmonar, paratraqueal derecha, hiliares bilaterales y axilar izquierda. La mayor de 22 mm subcarinal Corazón de tamaño normal. Se observan lesiones líticas a nivel de cuerpo vertebral T11 y en esternón. Escasas burbujas de gas en tejidos blandos periescapulares a derecha.

IMPRESIÓN DIAGNÓSTICA:
Adenopatías mediastínicas e hiliares, asociadas a engrosamiento pleural nodular y lesiones óseas líticas que sugieren diseminación metastásica de su enfermedad de referencia.